Informe de TC de tórax

Hallazgos:
Arbol traqueo-bronquial principal permeable. Derrame pleural derecho de pequeña cuantía, que se acompaña de algunas opacidades en banda basales derechas, correspondientes a atelectasias subsegmentarias. No se observan imágenes de condensación. Nódulos cálcificados de hasta 4 mm en los segmentos anterior y posterior del LSD (3) y basal lateral del LID (1), benignos. Nódulo sólido de 3 mm en el segmento lateral del LII. No se observan linfonodos mediastínicos aumentados de tamaño. Calcificaciones nodulares paratraqueales derechas, inespecíficas. Corazón de tamaño normal. Pericardio sin alteraciones. Grandes vasos mediastínicos de trayecto y calbre normales. Calcificaciones parietales de arteria aorta y sus ramas coronarias. Cambios degenerativos de columna dorsal.

Impresión:
Derrame pleural derecho de leve cuantía. Atelectasias subsegmentarias basales derechas. Ateromatosis calcificada aortocoronaria.